Informe de TC de tórax

Hallazgos:
Vía aérea principal permeable. Pequeños engrosamientos pleuroparenquimatosos biapicales. No han aparecido nódulos ni focos de condensación. Bandas parenquimatosas subpleurales en lóbulos inferiores, sin cambios. Enfisema paraseptal apical derecho leve. Superficies pleurales lisas. No se observa derrame pleural. Corazón de tamaño normal, sin derrame pericárdico. Aorta y tronco pulmonar de calibre conservado. Placas de ateroma hipondensas de la aorta y escasa ateromatosis calcificada coronaria. Escasa representación de la vena yugular izquierda y de la vena braquiocefálica ipsilateral, sin cambios. No se observan adenopatías mediastinicas. Esófago remanente dilatado con contenido líquido. Ascenso gástrico extrapleural posterolateral derecho, con anastomosis esofagogástrica permeable, sin masas circundantes ni colecciones adyacentes. No identifico lesiones óseas de aspecto agresivo. Espondilosis dorsal.

Impresión diagnóstica:
Estudio sin evidencia de diseminación torácica del primario conocido. Resto sin cambios.